Tomografía computada de tórax

Hallazgos:
El árbol tráqueo bronquial principal se observa permeable. Pequeñas opacidades en vidrio esmerilado en ambos lobulos inferiores de predominio periferico, con pequeñas imagenes quisticas. Finas bandas atelectasicas bibasales. Banda atelectasica subsegmentaria de la lingula asociada a bronquiectasias cilindricas por tracción. No observo linfonodos mediastínicos aumentados de tamaño. Extensa ateromatosis cálcica aórtica y coronaria. Corazón de tamaño normal Hernia hiatal grande paraesofagica con clips quirurgicos en pared gastrica. Fracturas costales consolidadas a izquierda.

Impresión:
No se observa imagenes sugerentes de lesión neoplásica Banda atelectasica cicatricial lingular. Los opacidades focales en vidrio esmerilado pueden corresponder a hipoventilación o areas de neumonia descamativa en paciente tabaquico. Hernia hiatal paraesofagica. Ateromatosis cálcica aórtica y coronaria.